Tomografía computada de tórax
Hallazgos: Traquea permeable. Lobectomia superior derecha Atelectasia cicatricial en el segmento superior y basal posterior del lóbulo inferior izquierdo con bronquiectasias asociadas. Atelectasia de aspecto cicatricial periférica en el lóbulo inferior derecho. Imagen quistica del lobulo medio sin cambios Se observan varios nodulos en pulmón derecho sin cambios, el mayor de 10 mm en lóbulo medio, Grandes vasos mediastínicos de trayecto y calibre conservado Cambios post pleurodesis y leve derrame pleural derecho sin modificaciones Catéter de reservorio de quimioterapia en hemitórax superior izquierdo con catéter con extremo distal en vena cava superior, sin cambios. Lifnonodos mediastinicos normales
Impresión: Control de neoplasia pulmonar, sin evidencia de recidiva. Nódulos pulmonares estables en tamaño.